Hallazgos:
Árbol traqueo-bronquial principal permeable. Se identifican múltiples focos en vidrio esmerilado y algunos focos de condensación de distribución predominantemente periférica, con algunas áreas debe engrosamiento septal liso con apariencia empedrado, que comprometen todos los lóbulos pulmonares de predominio en los lóbulos inferiores. Superficies pleurales y pericardio sin alteraciones. Corazón de tamaño normal. Grandes vasos mediastínicos de calibre trayecto normal. Ateromatosis aórtica. No se observan linfonodos mediastínicos mayores a 10 mm. No se identifican lesiones óseas de aspecto todo agresivo. En los segmentos visibles del abdomen se identifican colecistolitiasis y de divertículos de colon transverso sin signos de complicación.

Impresión:
Neumonía multifocal con patrón sugerente COVID-19. Colecistolitiasis. Diverticulosis de colon.